Informe de TC de tórax
Hallazgos: Árbol tráqueo-bronquial principal permeable. El pulmón izquierdo se encuentra reducido de tamaño, asociado a bronquiectasias de predominio en segmento apicoposterior del lóbulo superior y segmentos basales del lóbulo inferior, opacidades lineales y distorsión de la arquitectura, de aspecto cicatricial. No se evidencian sombras de condensación ni nódulos. No se observa derrame pleural ni neumotórax.. Grandes vasos mediastínicos de trayecto y calibre normal. No se observa linfonodos mediastínicos aumentados de tamaño. Corazón de tamaño normal.
Impresión diagnóstica: Bronquiectasias y cambios de aspecto cicatricial en pulmón izquierdo, asociado a disminución de volumen de este, probablemente en constexto postinfeccioso (¿TBC?).